INFORME DE TC DE TÓRAX
HALLAZGOS: Vía aérea principal permeable. No se observa condensación ni nódulos pulmonares mayores a 4 mm. Superficies pleurales y pericárdicas sin alteraciones. No se observa derrame pleural. Corazón de tamaño normal. Desarrollo de circulación colateral en el mediastino superior, posiblemente en contexto de trombosis antigua de vena innominada, previamente descrito. El tronco de la arteria pulmonar mide 26 mm. y la aorta ascendente mide 34 mm. Calcificaciones parietales aórticas, en tronco supra-aórtico y en arterias coronarias. No se observan linfonodos mediastínicos aumentados de tamaño. Esqueleto óseo sin alteraciones destructivas. Cambios degenerativos a nivel de columna en segmentos torácicos.
IMPRESIÓN: Examen sin evidencias de diseminación. Resto del examen sin alteraciones significativas.